Informe de TC de tórax

Antecedentes:
Cáncer de sigmoides post operado, obstrucción intestinal.

Hallazgos:
Artefacto por movimiento respiratorio, que disminuye la calidad de imagen. Tráquea permeable. Ocupación por secreciones del bronquio fuente derecho. Engrosamiento difuso de las paredes bronquiales. Atelectasia y bronquiectasias de los lóbulos medio e inferior derechos. Enfisema panacinar en los lóbulos inferiores. Focos de condensación extensos que comprometen los lóbulos medio e inferior derecho y en el segmento posterior del lóbulo superior derecho, en este último además se observa opacidades nodulares centrolobulillares. Pequeño foco de relleno alveolar periférico en el segmento apicoposterior de lóbulo superior izquierdo. Leve a moderado derrame pleural bilateral. Atelectasia del segmento basal posterior del lóbulo inferior izquierdo. Grandes vasos mediastínicos de calibre conservado, algunas calcificaciones parietales en la aorta y los troncos supraaórticos. Corazón de tamaño normal. Leve cantidad líquido pericárdico. Calcificaciones en arterias coronarias. Nódulo mediastínico prevascular derecho de 11 mm. Esqueleto torácico sin lesiones de aspecto agresivo. Sonda enteral avanzada a estómago.

Impresión:
Neumonía multifocal derecha, considerar neumonía aspirativa. Derrame pleural bilateral. Ateromatosis aortocoronaria. Leve derrame pericárdico. Nódulo mediastínico anterior derecho, que puede corresponder a adenopatía o ser de origen tímico. Enfisema pulmonar. Atelectasia crónica parcial del lóbulo medio y lóbulo inferior derecho.